TC de tórax
Hallazgos: Tráquea y bronquios principales permeables, de calibre conservado. Se observan dos nódulos sólidos pulmonares basales izquierdos, ambos de menor tamaño en comparación a examen previo, el mayor de ellos persiste con un discreto halo en vidrio esmerilado, en este control mide 11 mm en su diámetro mayor, el más pequeño de los nódulos mide 5 mm. No se identifican nuevos nódulos sólidos en el parénquima pulmonar. Grandes vasos mediastínicos de calibre conservado, con placas cálcicas parietales. Ganglio subcarinal actualmente corresponde a linfonodo de 5 mm de aspecto normal. Corazón de tamaño normal. No se observa derrame pericárdico. Nódulo tiroideo izquierdo, sin cambios.
Impresión: Control de lesiones pulmonares izquierdas, sugerentes de aspergilosis invasiva, de menor tamaño, en comparación a examen previo. Disminucion de tamaño de ganglio subcarinal.